TOMOGRAFÍA COMPUTADA DE TÓRAX
HALLAZGOS: Árbol tráqueo-bronquial principal permeable. Pequeña imagen sugerente de traqueocele en la pared posterolateral derecha de la tráquea. No se observa imágenes de condensación. Superficies pleurales y pericardio sin alteraciones. Corazón de tamaño normal. Grandes vasos mediastínicos de trayecto y calibre normales. No se observan linfonodos mediastínicos aumentados de tamaño. Esqueleto torácico sin alteraciones.
IMPRESIÓN: Examen sin evidencias de diseminación intratorácica de enfermedad de base.